TC DE TÓRAX

DESCRIPCIÓN DE HALLAZGOS:
Árbol traqueo bronquial principal permeable. Bronquiectasias cilíndricas en el segmentos basal posterior del LID, sin cambios. No se observan focos de condensación ni nódulos sospechosos. Persisten opaciades lineales de aspecto residual en segmento posterior del lóbulo superior derecho y segmentos basales de lóbulos inferiores. Superficies pleurales y pericardio sin alteraciones. Disminución del calibre de la vena yugular interna izquierda e interrupción del tronco braquiocefálico izquierdo, compatible con trombosis antigua permeabilizada por colaterales; sin cambios. Aorta y arteria pulmonar de calibre y trayecto normales. Placas de ateromas calcificadas en arco aórtico. Corazón de tamaño normal. Linfonodos mediastínicos de morfología y tamaño conservado. Pequeña hernia hiatal por deslizamiento de la anastomosis esófago yeyunal. Espondilosis de columna dorsal.

IMPRESIÓN:
Examen sin evidencias de diseminación actual. Densidades lineales de aspecto residual en lóbulo superior derecho y lóbulos inferiores, sin cambios respecto a examen previo. Ateromatosis aórtica. Pequeña hernia hiatal por deslizamiento.